Descripción de hallazgos: Vía aérea principal permeable. Leve dilatación bronquial en el lóbulo inferior derecho. No se observa focos de condensación. Opacidades reticulares subpleurales bilaterales de predominio basal, asociadas a bronquiolectasias por tracción y engrosamiento del intersticio interlobulillar, sin panalización. No se identifica nódulos de aspecto sospechoso. No se observa derrame pleural. Grandes vasos mediastínicos de calibre conservado. Calcificaciones parietales aórticas. Corazón de tamaño conservado. Calcificaciones en arterias coronarias. No se observa derrame pericárdico. Tiroides aumentada de tamaño, con múltiples nódulos bilaterales. No se observa adenopatías. Algunos linfonodos mediastínicos calcificados. Gran hernia hiatal con ascenso de fondo cuerpo gástrico al tórax y de asas de colon transverso, desplaza el corazón hacia anterior. Calcificaciones mamarias bilaterales. Acuñamientos vertebrales dorsales y lumbares múltiples, con colapso de cuerpo vertebral T8 y leve retropulsión de los fragmentos óseos hacia el canal raquídeo. Fractura antigua del manubrio esternal, con desplazamiento hacia posterior del fragmento proximal.
Impresión diagnóstica: Enfermedad pulmonar difusa con elementos de fibrosis, con patrón de posible UIP. Gran hernia hiatal según lo descrito. Ateromatosis aortocoronaria. Bocio nodular. Fracturas vertebrales múltiples y fractura del manubrio esternal.